Tomografía computada de tórax
Hallazgos: Árbol traqueo-bronquial principal permeable. No se observa imágenes de condensación. Nódulos de 5 mm en el segmento posterior del LSD (imagen 105), de 4 mm en el segmento apical del lóbulo superior derecho (43), de 4 mm en segmento posterior del lóbulo superior derecho y de 5 mm en el segmento superior del lóbulo inferior izquierdo (imagen 103). Nódulo en cisura menor de 2 mm (imagen132) y dos nódulos subpleurales en el LII de 3 y 2 mm (imágenes 109 y 107 respectivamente). Leve derrame pleural izquierdo. No se observa derrame pleural derecho. Pericardio sin alteraciones. Corazón de tamaño normal. Grandes vasos mediastínicos de trayecto y calibre normales. Adenopatías paracardiaca derecha de 10 mm y en cadena mamaria interna izquierda de 6 mm. Pequeñas adenopatías cervicales inferiores y paraaórticas izquierdas. En el aspecto posterior del noveno arco costal izquierdo se identifica lesión osteolítica con componente de partes blandas que compromete también la apófisis transversa izquierda de T9. Nódulos tiroideos hipodensos bilaterales. Varices en relación al esófago distal.
Impresión: Lesión de aspecto metástasico del noveno arco costal izquierdo con compromiso de la apófisis transversa izquierda de T9. Nódulos pulmonares bilaterales, indeterminados. Adenopatías paracardíacas, paraaórticas, cervicales inferiores izquierdas y en cadena mamaria interna izquierda. Leve derrame pleural izquierdo. Nódulos tiroideos.